Descripción de hallazgos:
Respecto a estudio previo se observa neumotórax izquierdo de moderada cuantía, asociado atelectasia pasiva del lóbulo superior e inferior ipsilateral. Atelectasia parcial del lóbulo medio. Leve enfisema centrolobulillar. Nódulos pulmonares sin cambios. Se observa disminución del derrame pleural respecto a estudio previo. Árbol tráqueo-bronquial principal permeable. Tubo orotraqueal bien posicionado. Sonda enteral ubicada en esófago con extremo distal avanzado a abdomen. Aorta de calibre y trayecto normal. Arteria pulmonar de calibre normal, no se observan defectos de llene. No se observan imágenes de condensación. Opacidades en vidrio esmerilado mal definidas, en lóbulo inferior derecho de aspecto hipoventilatorio que asocian bandas atelectásicas basales ipsilaterales. No se observan linfonodos mediastínicos aumentados de tamaño. Cámaras cardiacas de tamaño normal. Fracturas costales bilaterales y aplastamientos vertebrales.

Impresión diagnóstica:
Sin signos de un foco infeccioso pulmonar. Neumotórax izquierdo moderado asociado a atelectasia pasiva de lóbulos superior e inferior ipsilaterales. Resto del examen sin cambios al comparar con previos.